TC de tórax

Descripción de hallazgos:
Tráquea y bronquios principales permeables. Tubo endotraqueal a 41 mm de la carina, a la altura de las clavículas. Extensas condensaciones bilaterales de predominio central, y leve predominio superior, acompañadas de áreas de vidrio esmerilado y engrosamiento septal, conteniendo un patrón en "empedrado". Derrame pleural bilateral, moderado a derecha y leve a izquierda. Corazón de tamaño normal. Pericardio fino. Grandes vasos mediastínicos de trayecto calibre normales. Ateromatosis aórtica. No se observa adenopatías. Catéteres venosos yugular y subclavio derechos, con extremos distales en vena braquiocefálica derecha. Sonda enteral con extremo distal infradiafragmático. Corchetes en línea media supraumbilical. Persiste la disminución de altura de los cuerpos vertebrales dorsales. Fracturas costales anteriores bilaterales con signos de consolidación en evolución, no desplazada,.

Impresión:
Extenso compromiso condensante pulmonar bilateral. Entre el diagnóstico diferencial considerar distress respiratorio, hemorragia alveolar e infección. Derrame pleural bilateral, mayor a derecha.